Tomografía computada de tórax

Descripción de hallazgos:
Árbol traqueo bronquial principal permeable. Cánula de traqueostomía bien posicionada. Resolución significativa de las opacidades en vidrio esmerilado y el foco de condensación del LSI, persisten unas tenues opacidades en vidrio esmerilado en ambos lóbulos superiores. Además se observan algunos focos de relleno alveolar periféricos en el lóbulo superior derecho que estaban presenten previamente. No han variado significativamente las áreas de retículo subpleural asociadas a bronquiectasias y bronquiolectasias por tracción. Imágenes compatibles con panal en la región basal izquierda, sin cambios significativos Llama la atención engrosamiento de septos interlobulillares en la regiones superiores. La regiones basales son parcialmente evaluables debido a la presencia artefactos de movimiento. Derrame pleural bilateral leve. Corazón aumentado de tamaño a expensas de las cavidades izquierdas. Pericardio sin alteraciones. Calcificación del anillo mitral. Grandes vasos mediastínicos de trayecto y calibre normales. Placas ateromatosas calcificadas aorticas, de vasos supraaórticos y coronarios. Discreto aumento de tamaño de la adenopatía subcarinal, mide 15 mm, persisten las adenopatías paratraqueales, paraaórticas, subcarinales de hasta 12 mm, sin cambios. Fractura del tercio inferior del cuerpo del esternón. Catéter venoso subclavio derecho con extremo distal en vena cava superior. Sonda enteral avanzada en estómago. Leve cantidad líquido libre intra abdominal y leve edema de la pared vesicular.

Impresión:
Disminución significativa de las opacidades en vidrio esmerilado y focos de condensación visualizados previamente. Signos de enfermedad pulmonar intersticial difusa, con elementos de fibrosis, sin cambios significativos. Cardiomegalia. Signos de edema pulmonar intersticial. Derrame pleural bilateral leve Fractura del tercio inferior del cuerpo del esternón. Leve cantidad líquido libre intraabdominal.